Hallazgos: Árbol traqueo-bronquial principal permeable. Pulmones adecuadamente insuflados, sin imágenes de condensación ni nódulos. Superficies pleurales y pericardio sin alteraciones. Corazón de tamaño normal. Grandes vasos mediastínicos de trayecto y calibre normales. No se observan linfonodos mediastínicos aumentados de tamaño. Linfonodos de la cadena mamaria interna derecha de 5 mm y diafragmático anterior derecho de 6 mm, sin cambios. Nódulo tiroideo derecho de 8 mm. Reservorio de quimioterapia en región pectoral derecha con extremo distal en vena cava superior. Esqueleto torácico sin lesiones de aspecto agresivo.
Impresión: Examen sin cambios respecto a previos.